Informe de TC de tórax
Descripción de hallazgos: Artefacto de movimiento que limita parcialmente el estudio. Árbol traqueo-bronquial principal permeable. Extenso foco de condensación que compromete lóbulo medio e inferior derecho, y en menor medida segmento posterior del LSD. Atelectasia pasiva parcial del LID y subsegmentarias en língula y LII. No se observa nódulos sospechosos categóricos en parénquima evaluable. Moderado derrame pleural derecho y leve izquierdo. Cardiomegalia global con predominio de cavidades izquierdas. Calcificaciones en plano valvular aórtico y coronarias. Leve derrame pericárdico. Tronco de la arteria pulmonar mide 30 mm. Restantes grandes vasos mediastínicos de trayecto y calibre normales. Placas cálcicas parietales aórticas y en troncos supraaórticos. No se observan linfonodos mediastínicos aumentados de tamaño. Aumento de volumen mamario derecho con aumento de la densidad de los planos blandos y engrosamiento del plano dermo-epidérmico. Esqueleto torácico sin lesiones de aspecto agresivo. Cambios degenerativos multisegmentarios y aumento de la cifosis de la columna dorsal.
Impresión: Neumonía del lóbulo medio e inferior derecho. Moderado derrame pleural derecho y leve izquierdo. Leve derrame pericárdico. Cardiomegalia global de predominio de cavidades izquierdas. Degeneración cálcica valvular aórtica. Leve dilatación del tronco de la arteria pulmonar. Ateromatosis aortocoronaria y supraaórtica. Aumento de volumen y cambios edematosos mamarios derechos asociados a engrosamiento dermo-epidérmico. Se sugiere descartar origen neoplásico.